Informe de TC de tórax
Hallazgos: Árbol tráqueo-bronquial principal permeable. Grandes vasos mediastínicos de trayecto y calibre normal, con calcificaciones en arco áortico. Mínimo enfisema pulmonar. En ambos pulmones se observa un tenue patrón de atenuación en vidrio esmerilado con algunas áreas del respeto. Su distribución no presenta gradiente apicobasal y no se asocia a otros hallazgos. Bandas atelectásicas bibasales. No se observa derrame pleural. Linfonodos mediastínicos de tamaño normal. Corazón de tamaño normal.
Impresión: Tenue patrón de atenuación en vidrio esmerilado que dado el antecedente clínico puede representar una enfermedad intersticial asociada al tabaco (DIP). Mínimo enfisema.